Tomografía computada de tórax
Hallazgos: Árbol traqueo-bronquial principal permeable. Patrón micronodular de distribución perilinfática bilateral de predominio en lóbulos superiores, algunos confluentes formando nódulos de mayor tamaño de hasta 17 mm. Engrosamiento septal inter lobulillar hacia los lóbulos superiores. Enfisema paraseptal en lóbulo inferior derecho. Area de atenuación en vidrio esmerilado en el lobulo superior izquierdo cuya naturaleza no es posible precisar. Condensación y atelectasia del segmento superior y segmento basal posterior del lobulo inferior izquierdo. En el sector basal y posterior de este lóbulo se observa imagen sugerente de atelectasia redonda en formación. Engrosamiento pleural y leve derrame pleural bilateral, mayor a izquierda. Corazón de tamaño normal. Pericardio sin alteraciones. Ateromatosis de arterias coronarias. Grandes vasos mediastínicos de trayecto y calibre normales. Tronco de la arteria pulmonar mide 26 mm. Ateromatosis aortica y troncos supraaórticos. Adenopatías mediastínicas prevasculares, paratraqueales inferiores e infracarinales de hasta 14 mm. Nódulo mamario izquierdo, de densidad de partes blandas, ovalado que mide 15 mm. Esqueleto torácico sin lesiones traumáticas ni infiltrativas evidentes. Nódulos tiroideos de hasta 11 mm en LTI. Incidentalmente se identifica colelitiasis y quiste renal izquierdo.
Impresión: Patrón micronodular de distribución perilinfatica bilateral asociado a adenopatías mediastínicas. El diagnóstico diferencial incluye enfermedad granulomatosa , enfermedad por depósito y diseminación linfática de enfermedad neoplásica Engrosamiento pleural y leve derrame pleural bilateral. Nódulo mamario izquierdo. Evaluar en forma dirigida. Nodulos tiroideos.